Tomografía computada de tórax

Hallazgos:
Adquisición en espiración, lo que degrada la calidad de imagen. Vía aérea principal permeable. Tubo traqueal a 43 mm de la carina. Focos de condensación que comprometen gran parte de los lóbulos inferiores y el segmento lingular inferior. Vidrio esmerilado bilateral perihiliar. Leve engrosamiento del intersticio axial. Derrame pleural bilateral moderado. Grandes vasos mediastínicos permeables y de calibre conservado. Placas de ateroma parcialmente calcificadas aórticas y en troncos supraaórticos. Catéter yugular derecho con extremo distal en vena cava superior y catéter de Swan - Ganz con extremo distal en arteria lobar inferior derecha. Corazón aumentado de tamaño, a expensas de las cámaras izquierdas. El ventrículo izquierdo presenta marcado adelgazamiento parietal en la región apical, de aspecto secuelar isquémico. No se observa derrame pericárdico. Calcificaciones coronarias. Linfonodos mediastínicos prevasculares, paratraqueales superiores e inferiores derechos, subcarinales e hiliares derechos aumentados de tamaño hasta 14 mm. Sonda enteral avanzada a estómago. Esqueleto torácico sin lesiones destructivas. Pequeños nódulos hipodensos tiroideos bilaterales. Líquido libre peritoneal laminar en gotera parietocólica izquierda.

Impresión diagnóstica:
Moderado derrame pleural bilateral. Condensaciones bibasales. Signos de edema intersticial pulmonar. Ateromatosis aortocoronaria. Cardiomegalia. Adenopatías mediastínicas e hiliares derechas, inespecíficas.